TOMOGRAFÍA COMPUTADA DE TÓRAX

HALLAZGOS:
Vía aérea principal permeable. Hiperinsuflación pulmonar, con moderado a severo enfisema centro lobulillar y paraseptal, similar respecto a examen previo. Se ha resuelto la opacidad en vidrio esmerilado del lóbulo inferior derecho , un pequeño foco de consolidación cisural en el lóbulo superior derecho, y opacidad para hiliar a izquierda. No se observan opacidades pulmonares nuevas. Nódulos pulmonares calcificados bilaterales de hasta 3 mm. Superficies pleurales lisas. No hay derrame pleural. Corazón de tamaño normal. Calcificaciones de la válvula aórtica. Grandes vasos del mediastino de calibre normal. Ateromatosis aórtica cálcica. Linfonodos del mediastino de tamaño normal. Pequeña hernia hiatal por deslizamiento. No hay lesiones traumáticas ni destructivas en el esqueleto torácico. Lesión hipodensa hepática izquierda de similar tamaño. Divertículos de colon.

IMPRESIÓN:
Moderado enfisema pulmonar, sin cambios significativos. Resolución de múltiples opacidades pulmonares, lo que sugiere origen inflamatorio, no se demostró opacidades pulmonares nuevas. Ateromatosis aórtica cálcica. Lesión hipodensa hepática sin cambios. Divertículos de colon.